HALLAZGOS:
La masa mediastínica antero superior derecha ha experimentado leve aumento de tamaño. Actualmente mide 9.5cm en sentido anteroposterior (antes 8cm), mientras su tamaño en sentido transverso se mantiene en aproximadamente 13cm. Esta masa infiltra el pulmón adyacente, obliterando el bronquio para el segmento anterior del LSD. Oblitera además la rama arterial pulmonar para el lóbulo superior y la vena cava superior desde su origen, con circulación colateral en la pared torácica que drena a vena cava inferior a través de sistema acigos, vena lumbar ascendente y vena renal izquierda. Falta de representación de la vena subclavia izquierda y derecha, sugerente de secuela de trombosis. Se mantienen los focos de condensación periféricos en el lóbulo superior y áreas en vidrio esmerilado en el lóbulo medio. Ascenso del hemidiafragma derecho. Grandes vasos mediastínicos de calibre normal Ha desaparecido el derrame pleural derecho descrito en el examen previo. Estabilidad en los linfonodos supraclaviculares y mediastínicos bilaterales. Corazón de tamaño normal. No se observa derrame pericárdico.

IMPRESIÓN:
Masa mediastínica superior derecha de leve mayor tamaño que en estudios previos, que mantiene compromiso de arteria pulmonar para el lóbulo superior, la vena cava superior y oblitera el bronquio para el segmento anterior del LSD. Focos de condensación y opacidades en vidrio esmerilado pulmonares derechos sin cambios. Trombosis venosa subclavia bilateral proximal, de aspecto crónico.